Hallazgos:
Se cuenta con tomografia computada del 08/03/2013 para comparar, Persiste el compromiso difuso pulmonar bilateral y de predominio periférico, caracterizado por opacidades reticulares intra e interlobulillares, asociadas a bronquiectasias y bronquiolectasias por tracción, áreas en vidrio esmerilado y un área de incipiente panalizacion en el segmento anterior del LSI. No presenta cambios significativos con respecto a examen previo. Árbol traqueobronquial principal permeable. Superficies pleurales y pericardio sin alteraciones. Corazón de tamaño normal. Grandes vasos mediastinitos de trayecto normal. La aorta ascendente mide 43 mm. Ateromatosis aórtica calcificada. Persiste el aumento del número de linfonodos mediastinicos, sin cambios respecto al estudio previo. Esqueleto torácico sin alteraciones.

Impresión:
Enfermedad intersticial pulmonar difusa, asociada a elementos de fibrosis, sin cambios significativos respecto al estudio previo. Dilatación de la aorta ascendente. Ateromatosis aórtica.